Tomografía computada de tórax
Descripción de hallazgos: Vía aérea principal permeable, con algunas secreciones en el lumen de la tráquea. Engrosamiento bilateral difuso de las paredes bronquiales. No se observa focos de condensación. Nódulos de 6 mm (imagen 33) y de 5 mm (imagen 49) en el lóbulo superior izquierdo. No se observa derrame pleural. Finas adherencias pleurodiafragmáticas derechas. Leve enfisema paraseptal y centrolobulillar de predominio en lóbulos superiores. Tenues opacidades en vidrio esmerilado en segmentos basales del lóbulo inferior izquierdo, inespecíficas. Grandes vasos mediastínicos de calibre conservado. Calcificaciones parietales aórticas y en troncos supraaórticos. Corazón de tamaño normal. Calcificaciones coronarias. No se observa derrame pericárdico. Linfonodos mediastínicos de tamaño normal. Esqueleto torácico sin lesiones destructivas. Pequeñas imágenes hipodensas en el lóbulo hepático izquierdo de aspecto quístico.
Impresión diagnóstica: Enfisema pulmonar. Pequeños nódulos pulmonares izquierdos de naturaleza indeterminada. Ateromatosis aortocoronaria y de troncos supraaórticos.